TC DE TÓRAX

HALLAZGOS:
Árbol traqueo-bronquial principal permeable. Leve disminución del diámetro transverso de la tráquea superior, mide 7 mm. Pequeños focos de relleno alveolar peribroncovasculares en el segmento posterior del lóbulo superior derecho y los segmentos basales de los lóbulos inferiores. Atelectasia en banda lingular. Trazas del enfisema centrolobulillar. Corazón de tamaño normal. Calcificaciones en los velos de la válvula aórtica y las arterias coronarias. No se observa derrame pericárdico. Dilatación del tronco de la arteria pulmonar, mide 34 mm. Placas de ateroma calcificadas parietales aórticas y en el origen de los troncos supraaórticos. La aorta torácica de calibre normal. No se observa derrame pleural. Calcificación pleural de 19 mm en el segmento basal lateral del lóbulo inferior derecho. Hernias diafragmáticas posteriores bilaterales con contenido adiposo. No se observan linfonodos mediastínicos aumentados de tamaño. Linfonodos hiliares derechos calcificados. Esqueleto torácico sin lesiones de aspecto agresivo. Secuelas de fracturas costales anteriores bilaterales.

IMPRESIÓN:
Focos de relleno alveolar bilaterales, posiblemente de origen inflamatorio - infeccioso. Dilatación del tronco de la arteria pulmonar. Ateromatosis cálcica aortocoronaria.